Informe de TC de tórax

Hallazgos:
Vía aérea principal permeable. No se observa focos de condensación, tampoco enfisema. Varios nódulos pulmonares bilaterales (en número mayor a 10), los de mayor tamaño de hasta 10 mm, algunos con morfología de linfonodos intrapulmonares. Superficie pleural lisa, no se observa derrame. Pequeñas hernias diafragmáticas posteriores con contenido adiposo. Grandes vasos mediastínicos de calibre normal. Corazón de tamaño normal. Calcificaciones en arterias coronarias. No se observa derrame pericárdico. Tampoco adenopatías. Hígado aumentado de tamaño y disminuido de densidad. Lesión focal hipodensa en el segmento VII de 28 mm, que puede corresponder a quiste. Esqueleto torácico sin lesiones de aspecto agresivo.

Impresión:
Nódulos pulmonares bilaterales de naturaleza indeterminada. Ateromatosis coronaria. Hepatomegalia y esteatosis hepática difusa.